Tomografía computada de tórax

Descripción de hallazgos:
Árbol traqueo-bronquial principal permeable. Múltiples focos de condensación y opacidades en vidrio esmerilado de distribución perihiliar y periférica, algunos de morfología redondeada y presentan áreas con engrosamiento septal con apariencia de empedrado, que comprometen todos los lóbulos pulmonares, de predominio en lóbulo medio. Superficie pleural y pericardio sin alteraciones. Corazón de tamaño normal. Grandes vasos mediastínicos de trayecto y calibre normal. No se identifican linfonodos mediastínicos mayores de 10 mm. No se observan lesiones óseas de aspecto agresivo. En los segmentos visibles del abdomen se observa disminución de densidad hepática y divertículos de colon sin signos de complicación.

Impresión:
Neumonía multifocal con patrón sugerente COVID-19. Esteatosis hepática. Diverticulosis de colon.